TC de tórax

Hallazgos:
Examen técnicamente adecuado, con buena opacificación de la arteria pulmonar y sus ramas. No se observan defectos de llene en el árbol arterial pulmonar que sugieran trombos. Tronco de la arteria pulmonar de 24 mm de diámetro. Cámaras cardiacas de tamaño conservado, con relación VD/VI < 1. Venas cava superior e inferior en su segmento torácico permeables. Dilatación del sistema ácigos y de algunas afluentes dorsales paravertebrales. Resto de los grandes vasos mediastínicos sin alteraciones. No se observa linfonodos mediastínicos aumentados de tamaño. Superficies pleurales y pericardio sin alteraciones. Árbol traqueo-bronquial principal permeable. No se observa imágenes de condensación. Nódulos pulmonares sólidos redondeados, de contornos bien delimitados, de hasta 6 mm, ubicados en el lóbulo inferior izquierdo (imágenes 226 y 262, serie 2). Esqueleto torácico sin lesiones traumáticas ni infiltrativas evidentes.

Impresión diagnóstica:
Examen sin evidencias de tromboembolismo pulmonar. Circulación venosa colateral por el sistema ácigos. Nódulos pulmonares basales izquierdos, de naturaleza indeterminada.